HALLAZGOS: Vía aérea principal permeable. No se observa focos de condensación. Nódulos subpleurales de hasta 4 mm en el segmento ápico posterior del lóbulo superior izquierdo (imagen 103), en el segmento posterior del lóbulo superior derecho (imagen 143), y en el segmento lateral del lóbulo medio (imagen 194), sin cambios respecto a examen previo. No han aparecido nuevos nódulos. Superficie pleural y pericárdica sin alteraciones. Corazón de tamaño normal. Calcificaciones coronarias. Grandes vasos mediastínicos de calibre y trayecto normales, permeables. Ateromatosis cálcica aórtica y de vasos supra aórticos. No se observan linfonodos mediastínicos aumentados de tamaño. Nódulo hipodenso tiroídeo derecho de 4 mm. Esqueleto torácico sin lesiones infiltrativas.
IMPRESIÓN DIAGNÓSTICA: Nódulo subpleurales bilaterales sin cambios respecto a examen previo. Leve ateromatosis cálcica aorto-coronaria y de vasos supra aórticos. Nódulo tiroideo derecho, sin cambios.